Hallazgos:
Se logra adecuado contraste a nivel de arteria pulmonar y sus ramas segmentarias. Pequeña imagen sugerente de defecto de llene en rama subsegmentaria basal posterior derecha que impresiona corresponder a trombo. Arteria pulmonar de calibre normal, mide hasta 2,1cm de diámetro. La relación ventrículo derecho - ventrículo izquierdo es menor a 1 y no se observa desviación del tabique interventricular hacia la izquierda. Aorta toráxica, troncos arteriales supra aorticos y arteria pulmonar de calibre normales y permeables, con algunas placas ateromatosas aórticas calcificadas. Corazón de tamaño normal, sin derrame pericardico. Nódulo epipericardico anterior de 14 mm, inespecífico. Árbol tráqueo-bronquial principal de calibre normal y permeable. Pulmones bien insuflados con extenso enfisema paraseptal y centroacinar, sin focos de condensación evidentes. Nódulo pulmonar de base pleural con centro calcificado, de 11 mm, en el segmento apical derecho. Otro nódulo pulmonar espiculado de 10 mm, en el segmento basal lateral derecho. No hay derrame pleural ni neumotórax. No se observan linfonodos mediastinicos mayores de 10 mm.

Impresión:
Defecto de llene en rama subsegmentaria basal posterior derecha sugerente de trombo. Extenso enfisema paraseptal y centroacinar bilateral. Nódulo del lóbulo inferior del segmento basal lateral derecho, de aspecto sospechoso. Nódulo del lóbulo superior apical derecho, con calcificación central probablemente benigno. Nódulo epipericardico anterior, inespecífico. Pudiese corresponder a una adenopatía. Ateromatosis calcica aórtica.